Tomografía computada de tórax

Hallazgos:
Múltiples adenopatías mediastínicas paratraqueales, sub aórtica, en el compartimento subcarinal y ambos hilios pulmonares, que presentan grados variables de calcificación, y miden hasta 15 mm, la adenopatía subcarinal descrita se encuentra cercana al esófago y pudiera determinar imagen endoscópica de compresión extrínseca. Con respecto a estudio precedente no hay variación significativa de tamaño de las adenopatías descritas. Corazón levemente aumentado de tamaño, en forma difusa, calcificación severa de las arterias coronarias y moderada de la aorta torácica. Aorta descendente levemente tortuosa, sin dilataciones aneurismáticas. Tráquea y bronquios principales permeables, leve dilatación cilíndrica de bronquios segmentarios en lóbulo inferior izquierdo. Atelectasias cicatriciales parciales de la língula, lóbulo medio y segmentos basales de ambos lóbulos inferiores. Nódulo de 7 mm en lóbulo inferior izquierdo (imagen 296) sin cambios. No hay derrame pleural ni pericárdico. En imágenes del abdomen superior se observa un nódulo cortical del riñón izquierdo que parece corresponder a un quiste con contenido denso.

Impresión diagnóstica:
Adenopatías hiliares y mediastínicas parcialmente calcificadas. Nódulo pulmonar, que permanecen estables. Atelectasias pulmonares basales. Ateromatosis cálcica aórtica y coronaria, cardiomegalia.